TC de tórax

Descripción de hallazgos:
Vía aérea principal permeable. Nódulo de 3 mm en segmento lateral del lóbulo medio (imagen 70, serie 2). Nódulo subpleural de 5 mm en segmento basal posterior del lóbulo inferior derecho (imagen 99, serie 2). Tenue retículo subpleural de predominio en los segmentos basales posteriores de ambos pulmones. No se observan imágenes de condensación. Superficies pleurales y pericardio sin alteraciones. Corazón de tamaño normal. Grandes vasos mediastínicos de trayecto y calibre normal. Placas de ateroma calcificadas en arco aórtico y aorta descendente. No se observan linfonodos mediastínicos aumentados de tamaño. Espondilosis dorsal. Esqueleto torácico sin lesiones infiltrativas evidentes.

Impresión:
Pequeños nódulos pulmonares de aspecto inespecífico. Ateromatosis aórtica.